Tomografía computada de tórax
Descripción de hallazgos: Tráquea y bronquios principales permeables. Pequeño traqueocele posterolateral derecho. Grandes vasos mediastínicos de trayecto y calibre normales. Placas calcificadas en las paredes aórticas y plano valvular. Numerosas calcificaciones en territorio de arterias coronarias. Pericardio fino. Gruesos osteofitos en vértebras dorsales, provocando fina atelectasia por compresión y escasos fenómenos de fibrosis cortical en el pulmón adyacente del lóbulo inferior derecho.
Impresión: Ateromatosis aórtica y coronaria. Esclerosis de la válvula aórtica. Escasos fenómenos de fibrosis cortical periosteofitos en el lóbulo inferior derecho.